HALLAZGOS: Árbol traqueo-bronquial principal permeable. Pulmones adecuadamente insuflados. No se observan imágenes de condensación ni nódulos. Persiste la impactación mucosa en língula. Atelectasia subsegmentaria y banda cicatricial en lóbulo medio, sin cambios. Superficies pleurales y pericardio sin alteraciones. Corazón de tamaño normal. Grandes vasos mediastínicos de calibre y trayectos normales. No se observan linfonodos mediastínicos aumentados de tamaño. Persiste lesión osteolítica en plataforma inferior de T9, de bordes escleróticos, sin cambios. Además se observa una lesión esclerótica del cuerpo vertebral de L1 Mantiene reservorio de quimioterapia pectoral derecho, con extremo distal de catéter en vena cava superior.
IMPRESIÓN: Lesión osteolítica vertebral dorsal y esclerótica de L1 sospechosas de lesiones secundarias.